Antecedentes: Sd mielodisplasico, hemorragia alveolar. Cuadro inflamatorio no explicado. En búsqueda de nuevas imágenes pulmonares o poli adenopatias abdominales. Se cuenta con estudios previos, incluido angioTC de hace 12 días. Hallazgos Examen técnicamente adecuado, con buena opacificación de la arteria pulmonar y sus ramas y algunos artefactos de movimiento en lobulos inferiores No se observan defectos de llene del árbol arterial . El tronco de la arteria pulmonar mide 37 mm, dilatada. Corazón de tamaño normal, relación VD/VI menor a 1. Ateromatosis en aorta ascendente y arco aórtico. El resto de los grandes vasos mediastínicos con trayectos y calibres normales. Superficies pleurales y pericárdicas sin alteraciones Adenopatías hiliares y mediastinicas , de similares características que en estudio previo Árbol traqueobronquial principal permeable Aumento de la extensión del vidrio esmerilado en todos los lóbulos pulmonares, permanenciendo algunas áreas con distribución centrolobulillar. Se han agregado septos interlobulillar engrosados y focos peribroncovasculares en ambos lóbulos inferiores. No se observan nódulos sospechosos Aumento difuso de la densidad ósea. Secuelas de fracturas consolidadas costales bilaterales. No se observa lesiones agresivas. Espondilosis dorsal multisegmentarias, con prominentes osteofitos en los márgenes anteriores de los cuerpos dorsales medios.
Impresión: Sin evidencia de tromboembolia pulmonar agudo. Tronco de la arteria pulmonar dilatado, hallazgos compatibles con hipertensión pulmonar Adenopatías mediastínicas e hiliares inespecíficas. Hallazgos pulmonares compatibles con hemorragia alveolar en evolución. Osteoesclerosis difusa compatible con diagnóstico de mielodisplasia.